TC de tórax
Hallazgos: No se observa neumotórax. Acumulo de secreciones en traquea proximal. El lumen del bronquio intermedio y del segmento superior del lobulo inferior se observan ocupados, posiblemente por tapones mucosos. Grandes vasos mediastínicos de trayecto y calibre normal. Focos de condensación basales bilaterales, mayor a izquierda. Pequeño derrame basal izquierdo laminar. No se observa linfonodos mediastínicos aumentados de tamaño. Corazón aumentado de tamaño. Marcapaso en tejido celular subcutáneo con electrodo a nivel de ventrículo izquierdo. No es posible identificar el segundo electrodo.
Impresión: Foco de condensación bibasales, de predominio izquierdo. Sin evidencias de neumotorax.